TOMOGRAFÍA COMPUTADA DE TÓRAX
HALLAZGOS: Árbol tráqueo-bronquial principal permeable. No se observa focos de condensación. Nódulo calcificado en segmento basal posterior del lóbulo inferior izquierdo, benigno (imagen 253). No han aparecido nódulos pulmonares sospechosos. No se observa derrame pleural ni pericárdico. Corazón de tamaño normal. Vena cava superior izquierda que se conecta con las venas de drenaje del lóbulo superior izquierdo, y a través de la vena pulmonar superior izquierda también con la aurícula izquierda, con aspecto de una vena levocardinal, sin cambios. Restantes grandes vasos mediastínicos de calibre normal. No se observa linfonodos hiliares ni mediastínicos aumentados de tamaño. Esqueleto torácico sin lesiones óseas traumáticas ni infiltrativas evidentes.
IMPRESIÓN: Estudio sin evidencia de diseminación torácica. Vena levocardinal, que pudiera determinar algún grado de shunt de derecha a izquierda, sin cambios significativos.